TC de tórax

Hallazgos:
Tráquea y bronquios de calibre normal, permeables. Persiste derrame pleural izquierdo en receso costofrénico posterior leve asociado a engrosamiento pleural, de aspecto crónico, sin variación, con atelectasia redonda asociada de los segmentos basales posterior y lateral del lóbulo inferior izquierdo. Derrame pleural laminar derecho. Áreas de enfisema pulmonar de predominio centrolobulillar leve, sin cambios. No se observa condensaciones ni lesiones nodulares pulmonares. Corazón de tamaño normal. Arteria pulmonar de calibre normal. Ateromatosis aórtica, sin variación. Esófago - entero anastomosis sin alteraciones. No se han agregado adenopatías mediastínicas ni axilares. Osteopenia difusa. Extensos cambio degenerativos en columna vertebral y osificación del ligamento longitudinal anterior vertebral sugerente de de hiperostosis idiopática difusa. Secuelas de fracturas costales bilaterales.

Impresión diagnóstica:
Examen sin evidencias de compromiso metastásico por su enfermedad de base. No hay variaciones significativas respecto del control tomográfico previo del 24 de octubre del 2017.